Tomografía computada de tórax
Hallazgos: Examen técnicamente adecuado, con buena opacificación de la arteria pulmonar y sus ramas. No se observan defectos de llene en el árbol arterial pulmonar compatibles con trombos. Tronco de la arteria pulmonar de 27 mm de diámetro. Cámaras cardiacas de tamaño aumentado, predominantemente a nivel auricular, con relación VD/VI < 1. Prótesis en Valvulas mitral y aortica Grandes vasos mediastínicos sin alteraciones. Tenues placas de ateroma calcificadas en el aco aórtico. No se observan linfonodos mediastínicos aumentados de tamaño. Leve derrame plelural izquierdo con leve aumento en realción a examen previo y aparición de derrame pleural laminar a derecha. Superficie pericardica sin alteraciones. Árbol traqueo-bronquial principal permeable. Bandas atelesctásicas bibasales, de predominio a izquierda de mayor magnitud y extensión que en examen previo. Desviación escoliotica al decúbito, de convexidad a derecha Esqueleto torácico sin lesiones traumáticas ni infiltrativas evidentes. Alamabres de esternorrafia, continuos sin signos de fractura
Impresión: Examen sin evidencias de tromboembolismo pulmonar. Bandas atelectasicas bibasales mayor a izquierda, de mayor magnitud que en examen previo. Derrame pleural izquierdo leve, con leve aumento en relación a examen previo y aparición de derrame pleural laminar a derecha. Cardiomegalia.